Hallazgos:
Árbol traqueo-bronquial principal permeable. No se identifica imágenes de condensación. Pequeño nódulo de 3 mm en el segmento basal posterior del lóbulo inferior derecho, sin cambios respecto estudio previo. No han aparecido otros nódulos. Superficies pleurales y pericardio sin alteraciones. Grandes vasos mediastínicos de calibre y trayecto conservados. No se identifican linfonodos mediastínicos aumentado de tamaño. No se observa lesiones óseas infiltrativas ni destructivas. Tiroides aumentada tamaño con nódulos bilaterales hipodensos de hasta 10 mm. Cáncer de quimioterapia en región pectoral derecha con catéter con extremo distal en vena cava superior.

Impresión diagnóstica:
Nódulo pulmonar basal derecho sin cambios. Nódulos tiroideos bilaterales.